HALLAZGOS: Examen con adecuada opacificación de la arteria pulmonar y sus ramas, sin identificarse defectos de llene compatibles con trombos. El tronco de la arteria pulmonar mide 28 mm. Aorta torácica de calibre normal con mínima ateromatosis. Corazón de tamaño normal, con relación VD/VI menor a 1. Leve derrame pericárdico. Nódulo subpleural basal posterior izquierdo de 7 mm, benigno (imagen 298). No se observa derrame pleural. Tampoco se identifican adenopatías mediastínicas. Vía aérea principal permeable. No se observan focos de condensación ni nódulos sospechosos. Pequeño nódulo tiroideo derecho hipodenso de 4 mm. Articulación manubrioesternal congruente, de bordes irregulares y escleróticos, de aspecto erosivo, asociado a engrosamiento de partes blandas posiblemente sinovial. Hígado de forma, tamaño y densidad normales, con lesiones focales hipodensas de aspecto quístico de hasta 10 mm.
IMPRESIÓN DIAGNÓSTICA: Sin evidencia de tromboembolismo pulmonar. Cambios inflamatorios de la articulación manubrioesternal. Leve derrame pericárdico. Pequeño nódulo tiroideo derecho. Lesiones focales hepáticas hipodensas, de aspecto quístico.